Descripción de hallazgos:
Examen técnicamente adecuado, con buena opacificación de la arteria pulmonar y sus ramas. Se observa defecto de llene periférico, no oclusivo, a nivel de la arteria pulmonar derecha en su bifurcación hacia los segmentos del lóbulo superior derecho, compatible con trombo. El tronco de la arteria pulmonar mide 31 mm de diámetro. Cámaras cardiacas de tamaño conservado, con relación VD/VI menor a 1. Traqueomegalia asociada a divertículos traqueales. Hay marcada disminución de volumen pulmonar derecho con aumento de la expansión pulmonar izquierda y desplazamiento de estructuras mediastínicas a derecha asociado a múltiples bronquiectasias quísticas y saculares bilaterales de mayor cuantía a derecha y en lóbulos inferiores, sin observar niveles hidroaéreos. Hay engrosamiento bronquial bilateral. No se observan cambios significativos. Persiste patrón de atenuación en mosaico de perfusión bilateral extenso de predominio izquierdo, sin variaciones. Se observan algunas adenopatías mediastínicas a nivel del arco aórtico de hasta 13 mm. Grandes vasos mediastínicos de calibre normal. Superficies pleurales y pericardio sin alteraciones. Cardiomegalia.

Impresión:
Tromboembolismo pulmonar derecho con signos de cronicidad. Signos de hipertensión pulmonar caracterizada por leve dilatación de la arteria pulmonar. Traqueomegalia y bronquiectasias sin cambios significativos ni signos de complicaciones. Patrón en mosaico de perfusión. Cardiomegalia.